Hallazgos: Árbol traqueobronquial principal permeable. Artefacto de movimiento respiratorio en ambos lóbulos inferiores. No se observan focos de condensación. Nódulos pulmonares sólidos en el segmento posterior del LSD (imagen 83 y 100), de 8 y 5 mm y en el segmento basal posterior del LID (imagen 209) de 6 mm, sin cambios. Nódulo sólido en el segmento basal posterior del LID (imagen 224), mide actualmente 6 mm (previamente 5 mm). Pequeña opacidad nodular mal definida en el segmento basal posterior del LID (imagen 193). Nódulo sólido en el segmento apicoposterior del LSI (imagen 23), de 5 mm, sin cambios. No han aparecido nuevos nódulos pulmonares. Fina banda atelectásica subsegmentaria basal izquierda. Sin derrame pleural. Grandes vasos mediastínicos de calibre habitual. Vasos supraaórticos de trayecto tortuoso. Ateromatosis cálcica y no cálcica de vasos supraaórticos, aorta y arterias coronarias. Corazón de tamaño normal, sin derrame pericárdico. No han aparecido linfonodos mediastínicos mayores a 10 mm. Linfonodos hiliares izquierdos calcificadas, benignos. Sin lesiones óseas de aspecto agresivo. Acuñamiento anterior de cuerpo vertebral L1, sin cambios significativos.
Impresión diagnóstica: Nódulos pulmonares sólidos bilaterales, sin variaciones significativas. El resto del estudio sin cambios.